Tomografía computada de tórax

Hallazgos:
Árbol traqueo-bronquial principal permeable. Han aparecido tenues opacidades en vidrio esmerilado, de distribución difusa y predominio en lóbulos superiores, sin alteración de la arquitectura pulmonar ni panalización. Persiste nódulo cavitado de 4 mm en el LSI (im 37), sin cambios. El nódulo sólido subpleural del LSD actualmente mide 4 mm (antes 6 mm) y se ha cavitado (im 42). No se aprecian nuevos nódulos sospechosos ni focos de condensación. No se observa derrame pleural. Aorta y arteria pulmonar de calibre normal. No se observa adenopatías mediastínicas. Linfonodo hiliar derecho de 8 mm, sin cambios. Esqueleto torácico sin lesiones traumáticas ni infiltrativas evidentes. Tiroides aumentada de tamaño, sin cambios. Catéter de quimioterapia con su extremo distal en VCS. Pequeñas hernias diafragmáticas posteriores con contenido adiposo.

Impresión:
Disminución de tamaño del nódulo del lóbulo superior derecho. Enfermedad pulmonar difusa bilateral caracterizada por vidrio esmerilado, sin elementos de fibrosis. Considerar reacción a drogas.